Informe de TC de tórax
Hallazgos: Los nódulos pulmonares menores de 4 mm de diámetro no presentan cambios. Bronquiectasias en el lóbulo inferior derecho. El bronquio del segmento basal medial del lóbulo inferior derecho y segmento basal posterior se observan ocluidon por secreciones. También se observa impactación mucosa de bronquios sub segmentarios hacia distal aunque se aprecia mejoría con respecto a examen previo. En el parénquima del lóbulo inferior derecho adyacente a las bronquiectasias se observa zonas hiper lúcidas que posiblemente representan zonas de atrapamiento secundario a bronquitis constrictiva secundaria. Bronquiectasias en la língula, con atelectasia cicatricial del segmento lingular inferior. Esto no presenta cambios con respecto a Tac previo. Bronquiectasias cilíndricas escasas en el lóbulo inferior izquierdo, sin cambios. También se observan algunas bronquiectasias cilíndricas aisladas en el segmento posterior del lóbulo superior derecho, también sin cambios con respecto a TC previo. Las paredes bronquiales se observan engrosadas. Ha aparecido una banda atelectásica en el lóbulo medio, con oclusión parcial de bronquio del segmento lateral y completa del bronquio del segmento medial, ocupado por secreciones.
Impresión: Bronquiectasias en los segmentos mencionados con impactación mucosa en algunos de ellos, lo que ha experimentado discreta mejoría con respecto a TC previo. Atelectasia segmentaria del lóbulo medio, secundaria a impactación mucosa de vía aérea de bronco segmentarios.